TC de tórax
Descripción de hallazgos: Árbol traqueo-bronquial principal permeable. Atelectasias bibasales subsegmentarias. No se observan imágenes de condensación. Aparición de dos nuevos nódulos en el segmento apical del LSD , que miden ambos 3 mm (Imágenes 27 y 49). Resto de nódulos sin cambios respecto a examen previo. Superficies pleurales y pericardio sin alteraciones. Corazón de tamaño normal. Pericardio sin alteraciones. Grandes vasos mediastínicos de calibre conservado, permeables. El tronco de la arteria pulmonar mide 22 mm. No se identifica linfonodos mediastínicos aumentados de tamaño. No se visualizan lesiones óseas destructivas. Reservorio de QT en región pectoral derecha, con extremo distal del catéter ubicado en la vena cava superior insinuándose en aurícula derecha.
Impresión: Aparición de dos nuevos nódulos pulmonares apicales del LSD. Resto sin cambios respecto a examen previo.